TC DE TÓRAX
HALLAZGOS: La aorta torácica presenta un calibre normal en todos sus segmentos. Algunas placas ateromatosas calcificadas en el cayado aórtico. No se identifica flap de disección, hematomas ni estenosis significativa. Las medidas aproximadas de la raíz y de la aorta torácica son: Anillo aórtico 26.6 mm Porción sinusal 33.5 mm Unión sinotubular 27.8 mm Aorta ascendente tubular 33 mm Arco proximal 32.4 mm Arco distal 27.1 mm Istmo 25 mm Aorta a nivel del diafragma de 23.9 mm. Troncos supraaórticos de configuración habitual, sin lesiones. Tronco de la arteria pulmonar de 27 mm de diámetro. Corazón de tamaño normal. Pericardio sin alteraciones. Calcificaciones en arterias coronarias y en los velos de la válvula aórtica. Venas yugulares internas y subclavias permeables, de calibre normal y simétricas. Disminución de calibre de la vena axilar derecha y de la porción visible de la vena braquial derecha, con contraste en fase venosa y desarrollo de pequeñas colaterales venosas a este nivel. No se observa linfonodos mediastínicos mayores de 10 mm. Superficies pleurales y pericardio sin alteraciones. Árbol traqueo-bronquial principal permeable. Pulmones sin imágenes de condensación. Nódulo de 6 mm en el segmento basal lateral del lóbulo inferior izquierdo (Imagen 198), que no presenta variaciones. Bandas atelectásicas en lóbulo superior derecho y lóbulo medio. Trazas de enfisema centroacinar. Esqueleto torácico sin lesiones traumáticas ni destructivas evidentes. Reservorio de quimioterapia en la región pectoral anterior derecha con catéter con su extremo distal en la vena cava superior.
IMPRESIÓN: Signos de trombosis venosa crónica axilar y braquial derecha. Nódulo pulmonar en el segmento basal lateral del lóbulo inferior izquierdo, indeterminado, estable. Ateromatosis aortocoronaria.